INFORME DE TC DE TÓRAX
DESCRIPCIÓN DE HALLAZGOS: Aorta torácica de calibre y trayecto conservados en todos sus segmentos. No se observan dilataciones aneurismáticas ni flaps de disección. Ateromatosis calcificada de la aorta torácica y de sus ramas coronarias. Tronco de la arteria pulmonar de 30 mm de diámetro, de mayor tamaño respecto a estudio previo. Corazón de tamaño aumentado. Pericardio sin alteraciones. No se observa linfonodos mediastínico mayores de 10 mm. Árbol traqueo-bronquial principal permeable. Enfisema paraseptal y centrolobulillar, de predominio lóbulos superiores. Bandas atelectásicas subsegmentarias bibasales. Nódulo solido con calcificación central de 11 mm en el segmento superior del LII No se observa derrame pleural. Nódulos tiroideos bilaterales, sin cambios significativos en estudio previo. Secuela de fractura de la 11a costilla izquierda.
IMPRESIÓN DIAGNÓSTICA: Ateromatosis calcificada aortocoronaria. Aumento de calibre del tronco de la arteria pulmonar. Nódulo pulmonar calcificado de aspecto benigno. Enfisema pulmonar, sin cambios significativos. Nódulos tiroideos bilaterales, sin cambios.